Hallazgos:
Traquea y bronquios principales permeables. No se observan imágenes de condensación ni nódulos sospechosos. No se observa derrame pleural. Corazón de tamaño normal. Grandes vasos mediastínicos de trayecto y calibre conservado. Linfonodos mediastínicos de tamaño normal. En ventana ósea no se observa lesiones traumáticas ni destructivas. El índice de Haller es de 3.1, medido a nivel de T6 en inspiración.

Impresión:
Examen sin hallazgos patológicos.